TC de tórax
Hallazgos: Árbol traqueo-bronquial principal permeable. En el LSI se observa una masa de partes blandas que determina retracción del tejido pulmonar adyacente, comprime el bronquio para el LSI y se encuentra aproximadamente a 27 mm del hilio. Mide aproximadamente 50 x 40 mm, se asocia a severo derrame pleural loculado circunferencial ipsilateral y atelectasias pasivas principalmente basales. La lesión descrita impresiona extenderse a través de la cisura al LII donde se observan algunas imágenes nodulares confluentes que forman una lesión sólida de 36 mm. Múltiples nódulos sólidos bilaterales el mayor de 7 mm en el segmento basal posterior del LID (imagen 278). No se identifican focos de condensación. Pericardio sin alteraciones. Corazón de tamaño normal. Calcificaciones en arterias coronarias. Grandes vasos mediastínicos de trayecto y calibre normales. Algunas placas ateromatosas calcificadas aorticas. No se observan linfonodos mediastínicos aumentados de tamaño. Esqueleto torácico sin lesiones infiltrativas evidentes. Nodulo mamario derecho calcificado de 12mm. Nódulo tiroideo izquierdo de 16 mm. Quiste hepático de aspecto simple de 20 mm en el segmento IV.
Impresión diagnóstica: Masa retráctil de aspecto neoplásico en el LSI. Nódulos pulmonares bilaterales, que impresionan corresponder a implantes secundarios. Severo derrame pleural izquierdo loculado. Ateromatosis aorto-coronaria. Nódulo tiroideo izquierdo.